TOMOGRAFÍA COMPUTADA DE TÓRAX

DESCRIPCIÓN DE HALLAZGOS:
Examen técnicamente adecuado, con buena opacificación de la arteria pulmonar y sus ramas. No se observan defectos de llene en el árbol arterial pulmonar compatibles con trombos. Tronco de la arteria pulmonar de 26 mm de diámetro. Cámaras cardiacas de tamaño conservado, con relación VD/VI < 1. No se observan linfonodos mediastínicos aumentados de tamaño. No se identifica derrame pleural. Pericardio sin alteraciones. Árbol traqueo-bronquial principal permeable. Las opacidades pulmonares parcheadas en vidrio esmerilado y condensaciones, bilaterales son de leve mayor cuantía que en estudio previo y con similar distribución, han aumentado especialmente en lóbulo medio y lóbulos inferiores. Pequeña hernia hiatal por deslizamiento Esqueleto torácico sin lesiones traumáticas ni destructivas.

IMPRESIÓN DIAGNÓSTICA:
Examen sin evidencias de tromboembolismo pulmonar. Neumonía multifocal de leve mayor cuantía que en estudio previo. Pequeña hernia hiatal.